Antecedentes clínicos: Sepsis severa sin foco en estudio.
Descripción de hallazgos: Vía aérea principal permeable. No se identifican imágenes de condensación, tampoco nódulos de aspecto sospechoso. Algunas atelectasias subsegmentarias en ambos campos pulmonares, mayores a izquierda, de predominio basal. No se observa derrame pleural. Corazón de tamaño normal. No se observa derrame pericárdico. Ateromatosis cálcica coronaria. Aorta de calibre normal con algunas calcificaciones parietales marginales. origen común de la arteria carótida interna izquierda y el tronco arterial braquiocefálico derecho, los vasos supraaórticos presenta algunas calcificaciones parietales. Tronco principal de la arteria pulmonar levemente dilatado hasta 32 mm. No se observan adenopatías mediastínicas ni hiliares. Nódulo tiroideo izquierdo de 5 mm. Fractura compresiva del cuerpo vertebral D6, D11 y L1.
Impresión: Atelectasias subsegmentarias bilaterales, predominio bibasal, mayores a izquierda. Ateromatosis calcificada aórtica y de vasos supraaórticos y coronarios. Dilatación del tronco arterial pulmonar. Fractura compresiva del cuerpo vertebral dorsales y lumbar. Nódulo tiroideo izquierdo.